Hallazgos: Árbol traqueobronquial principal permeable. Enfisema paraseptal y centroacinar de predominio biapical leve. Estabilidad de los nódulos sólidos descritos en estudio previo, el del segmento basal posterior del LII, mide 5 mm (imagen 200) y el del segmento anterior del LSD, pericisural, mide 6 mm (imagen 149). El resto de los nódulos menores de 4 mm no presentan cambios. No se identifican nuevos nódulos pulmonares. Parénquima pulmonar sin imágenes de condensación. Finas imágenes de retículo periférico en el aspecto posterior de los lóbulos inferiores que no se modifican en la adquisición en prono, inespecíficas. Superficie pleural y pericardio sin alteraciones. Corazón de tamaño normal. Pequeñas calcificaciones en el miocardio que sugiere secuelas de un proceso isquémico previo. Stent en arteria DA. Grandes vasos del mediastino de trayecto y calibre normales. Ateromatosis cálcica del arco aórtico, de la aorta descendente y del tronco braquiocefálico. No se identifican adenopatías mediastínicas según criterio tamaño. No se identifica lesiones óseas traumáticas ni destructivas. Incipientes cambios degenerativos de la columna vertebral.
Impresión: Leve enfisema pulmonar. Estabilidad de los pequeños nódulos pulmonares Ateromatosis aortocoronaria.